Tomografía computada de tórax
Descripción de hallazgos: Tráquea y bronquios principales permeables. Focos de condensación y opacidades en vidrio esmerilado bilaterales, con mayor compromiso en el lóbulo superior e inferior derecho. Imágenes reticulares de distribución periférica, mayor hacia los lóbulos inferiores, asociado a bronquiectasias por tracción. No se observa panal. Densidad irregular de 27 mm en segmento apical del lóbulo inferior izquierdo (imagen 112). Nódulo de 5 mm en segmento anterior del lóbulo superior izquierdo, sin cambios. Nódulos calcificados derechos, benignos. Leve derrame pleural, mayor a derecha, con componente cisural. No se observa derrame pericárdico. Corazón aumentado de tamaño. Ateromatosis cálcica de arterias coronarias. Tronco de la arteria pulmonar mide 32 mm. Resto de grandes vasos mediastínicos de trayecto y calibre normales. Ateromatosis cálcica de la raíz aórtica, arco aórtico y troncos supraaórticos. No se observa adenopatías mediastínicas. Linfonodos mediastínicos calcificados. Esqueleto torácico sin lesiones traumáticas ni destructivas. Quiste simple renal izquierdo que mide 46 mm.
Impresión: Focos de condensación compatibles con neumonía. Densidad irregular en el lóbulo inferior izquierdo, se sugiere controlar. Leve derrame pleural bilateral. Enfermedad pulmonar intersticial, con elementos de fibrosis. Cardiomegalia. Dilatación del tronco de la arteria pulmonar. Ateromatosis aortocoronaria y troncos supraaórticos.